INFORME DE TC DE TÓRAX

HALLAZGOS:
Cambios postquirúrgicos de cirugía cardíaca reciente, caracterizados por clips quirúrgicos en mediastino anterior, edema y enfisema de partes blandas cervicotorácicas anteriores moderado, además de leve hemopericardio. Mínimo neumomediastino. Tubos de drenaje subxifoideos pleurales en el tercio posterosuperior de ambos espacios pleurales y un tubo en el mediastino. Pequeña colección hemática en el mediastino anterior, en fase venosa se observa fina salida del medio de contraste desde vena innominada, mide 36 x 39 x 43 mm. Aorta torácica y troncos supraaórticos permeables. Catéter yugular derecho con extremo distal en aurícula derecha. Tronco de la arteria pulmonar de 28 mm de diámetro, permeable, así como sus ramas principales. Cámaras cardiacas de tamaño conservado. Tubo traqueal con su extremo distal bajo, a 16 mm de la carina. Pulmones sin imágenes de condensación ni nódulos sospechosos. Atelectasias subsegmentarias bibasales. Leve engrosamiento septal liso pulmonar bilateral. Derrame pleural bilateral leve. Neumotórax laminar bilateral. No se observa linfonodos mediastínicos aumentados de tamaño. Esqueleto torácico sin lesiones destructivas ni infiltrativas evidentes. Alambres de cerclaje esternal sin signos de fractura. Electrodos epicárdicos. Prótesis mamarias bilaterales. Hematoma en el espesor del músculo pectoral menor derecho de 34 x 20 mm.

IMPRESIÓN:
Cambios postquirúrgicos mediastínicos, según lo descrito, con leve hemopericardio y pequeño hematoma mediastínico anterior, con signos de sangrado venoso activo. Algunos signos de edema pulmonar. Leve derrame pleural bilateral. Tubo traqueal de ubicación baja. Hematoma del músculo pectoral menor derecho.